Hallazgos: Examen técnicamente adecuado, con buena opacificación de la arteria pulmonar y sus ramas. No se observan defectos de llene en el árbol arterial pulmonar compatibles con trombos. Tronco de la arteria pulmonar de 28 mm de diámetro. Corazón aumentado de tamaño a expensas de cámaras izquieras, con relación VD/VI menor a 1. Grandes vasos mediastínicos sin alteraciones. No se observan linfonodos mediastínicos aumentados de tamaño. Superficies pleurales sin alteraciones. Mínima cantidad de líquido pericardico. Árbol traqueo-bronquial principal permeable. Hipoinsuflación pulmonar. Áreas de rreleno alveolar difusas, confluentes en los segmentos apical y posterior del lobulo superior derecho, lóbulo medio, segmentos basales del lóbulo inferior derecho y segmentos basal del lóbulo inferior izquierdo. Infiltrado en vidrio esmerilado bilateral difuso. Esqueleto torácico sin lesiones traumáticas ni infiltrativas evidentes.
Impresión: Examen sin evidencias de tromboembolismo pulmonar actual. Focos de relleno alveolar y vidrio esmerilado bilateral, que puee estar en el contexto inflamatorio-infeccioso. Cardiomegalia a expensas de cavidades izquierdas. Tronco de la arteria pulmonar de calibre en límite alto. Mínimo derrame pericardico izquierdo.